Tomografía computada de tórax
Hallazgos: Traquea y bronquios principales permeables. Foco de condensación en segmento superior del LII, de 4 cm de extensión cefalocaudal, con centro hipodenso (de aproximadamente 2 cm), asociado a engrosamiento septal circundante y de pleura visceral, con leve derrame ipsilateral. En la región basal se aprecian otros dos pequeños focos de menor tamaño. Leve enfisema centroacinar en ambos lóbulos superiores. Ateromatosis aortica con leve dilatación en el cayado y la aorta descendente de hasta 36 mm. Adenopatías hiliares izquierdas de hasta 7 mm. Linfonodos mediastínicos levemente aumentados de tamaño, hasta 9 mm a nivel periesofágico. Corazón de tamaño normal. Leve cantidad de líquido pericárdico. Signos de espondilosis dorsal.
Impresión: Hallazgos compatibles con neumonia necrotizante en LII, asociada a adenopatías hiliares ipsilaterales y leve derrame pleural. Se sugiere control. Leve enfisema pulmonar. Ateromatosis aórtica.